TC DE TÓRAX
HALLAZGOS: Vía aérea central permeable. Nódulo en vidrio esmerilado de 7 mm de diámetro en el lóbulo superior derecho (imagen 67). Nódulos pulmonares bilaterales de hasta 4 mm en el lóbulo inferior derecho. Opacidades triangulares pulmonares en língula y lóbulo medio de aspecto atelectásico. No se observa derrame pleural ni neumotórax. Grandes vasos mediastínicos de trayecto y calibre normales. Corazón de tamaño normal. Calcificaciones en el anillo valvular aórtico. No se observa linfonodos mediastínicos aumentados de tamaño.
IMPRESIÓN: Pequeños nódulos pulmonares bilaterales de naturaleza indeterminada. Se sugiere control del nódulo en vidrio esmerilado para evaluar persistencia.